Informe de TC de tórax
Hallazgos: Árbol tráqueo-bronquial principal permeable. No se observa nódulos pulmonares. Imagen aislada de enfisema centrolobulillar en el segmento anterior del lóbulo superior derecho. Adenopatías mediastínicas paratraqueales derechas. En el esqueleto visible no se observa lesiones. Masa en la mama derecha de aproximadamente 3,3 cm de diámetro. En la región axilar derecha se observa una adenopatía de 4,7 cm.
Impresión: Ca de mama derecha. Adenopatías axilares ipsilaterales. Adenopatías mediastínicas paratraqueales derechas.